TC de tórax
Hallazgos: La mayoría de las adenopatías mediastínicos han disminuido de tamaño respecto a estudio previo, al igual que las adenopatías hiliares bilaterales. Árbol tráqueo-bronquial principal permeable. En el lumen del bronquio intermedio ha aparecido una imagen nodular, de 5 mm de diámetro, que no se modifica en control tomográfico realizado días posteriores, lo cual es sugerente de implantación secundaria. Grandes vasos mediastínicos de trayecto y calibre normal. Pulmones bien insuflados. Se observan múltiples nódulos pulmonares bilaterales, estables o de menor tamaño respecto a estudio previo. No se observa derrame pleural. Corazón de tamaño normal. Arco aórtico con calcificaciones parietales.
Impresión: Control de Ca celulas renales etapa IV, con nódulo de reciente aparición altamente sugerente de implantación secundaria endobronquial. Discreta disminución de tamaño de la mayoría de los nódulos pulmonares y adenopatías hiliares y mediastínicas.